Informe de TC de tórax
Hallazgos: Tráquea y bronquios permeables y de calibre normal. Grandes vasos de configuración y calibre conservado. Se mantiene opacidad nodular de 6 mm de diámetro, sin cambios al comparar con estudio previo. Ndulo pulmonar en segmento basal posterior izquierdo de 4 mm sin cambios de tamaño. No se observan otros nódulos. No se observan focos de condensación. Superficies pleurales normales. Corazón de tamaño normal. No se observan linfonodos hiliares o medistínicos aumentados de tamaño. No se identifican lesiones óseas.
Impresión: Opacidad nodular derecha y nódulo pulmonar izquierdo, sin cambios al comparar con estudio previo.